Hallazgos:
Examen técnicamente limitado por artefactos de movimiento. Nódulo en vidrio esmerilado de 22 mm en el segmento lateral del lóbulo medio (imagen 155), asociado a pequeña formacion quistica de contenido aéreo de 8 mm (imagen. Nódulo mixto de 15 mm de diámetro en el segmento apicoposterior de lóbulo superior izquierdo con centro sólido de 11 mm (imagen 86). Nodulo solido de contorno irregular en el segmento apical del LSD, de 9 mm, con dilatación de bronquios adyacentes (imagen 70). Nódulo sólido de 8 mm en el segmento apical del LSD (imagen 85). Numerosas opacidades en vía esmerilado centrolobulillares bilaterales con compromiso predominante en lóbulos superiores. Escasas imágenes de enfisema paraseptal y trazas de enfisema centrolobulillar. Grandes vasos mediastínicos de trayecto y calibre normales. Placas ateromatosas calcificadas en paredes aórticas. No se observa linfonodos mediastínicos aumentados de tamaño. Puentes coronarios. Extensas calcificaciones en territorio de arterias coronarias. Pericardio fino. No se observa derrame pleural. Tráquea y bronquios principales permeables. Dilatación focal de rama arterial del segmento basal posterior del lóbulo inferior derecho.

Impresión diagnóstica:
Nódulos pulmonares sólidos y sub sólidos bilaterales. Se sugiere controlar y en caso de persistir los nódulos subsólidos, considerarlas lesiones sospechosas de neoplasia (particularmente el nódulo mixto con centro solido de 11 mm). Opacidades centrolobulillares bilaterales compatibles con bronquiolitis respiratoria asociada a hábito tabáquico. Enfisema leve.